TC de tórax
Hallazgos: Desfibrilador implantable en pared torácica superior izquierda, presentando en relación a su sitio de inserción una colección con densidad de líquido que mide 7 x 3 cm, bien delimitada. Coils de estimulación a nivel de vena cava superior y ventrículo derecho, electrodos posicionados en ventrículo derecho, orejuela y rama intraventricular anterior del seno coronario. Corazón globalmente aumentado de tamaño, aumento de calibre de la arteria pulmonar. Aorta de calibre normal con calcificaciones en el arco. Derrame pleural bilateral de leve cuantía. No hay derrame pericárdico. Tráquea y bronquios principales permeables, parénquima pulmonar de atenuación no homogénea, con atelectasia compresiva de los segmentos basales de los lóbulos inferiores así como lingular inferior. Nódulo de forma irregular, parcialmente calcificado, de aproximadamente 8 mm en segmento anterior de lóbulo superior izquierdo.
Impresión diagnóstica: Colección líquida en relación a bolsillo de desfibrilador en pared torácica superior izquierda. Importante cardiomegalia. Leve derrame pleural bilateral. Nódulo pulmonar del lóbulo superior izquierdo de aspecto indeterminado. Signos de hipertensión pulmonar.